TOMOGRAFÍA COMPUTADA DE TÓRAX

HALLAZGOS:
Tráquea y bronquios fuentes permeables. Grandes vasos mediastínicos de calibre y trayecto conservado. Pulmones bien insuflados. Enfisema centrolobulillar y paraseptal. Bandas atelectásicas bibasales. En segmento lateral del lóbulo inferior derecho existe un nódulo sólido de aproximadamente 12 mm, lobulado. En examen de abdomen del 2 de mayor correspondía a una pequeña opacidad triangular. No observo otras lesiones. Linfonodo paratraqueal superior e inferior derecho de 6 y 9 mm, respectivamente. Corazón aumentado de tamaño. Calcificaciones parietales en arco aórtico y aorta descendente. No observo lesiones en ventana ósea. En cortes abdominales altos destacan lesiones hipodensas en bazo, páncreas, renales y glándulas suprarrenales. Nódulo peritoneal. Colelitiasis.

IMPRESIÓN DIAGNÓSTICA:
Bandas atelectásicas bibasales. Nódulo pulmonar en el lóbulo inferior derecho que puede corresponder a una metástasis. Enfisema centrolobulillar y paraseptal. Lesiones focales esplénicas, páncreas, renales y de glándulas suprarrenales.